Informe de TC de tórax

Descripción de hallazgos:
Árbol traqueo-bronquial principal permeable. Tráquea con morfología en vaina de sable. Engrosamiento de las paredes bronquiales. Severo enfisema buloso centrolobulillar en ambos pulmones, predominio en lóbulos superiores y lóbulo medio. Opacidades lineales y disminución de volumen en ambos lóbulos superiores mayor a derecha, con un área de relleno alveolar ipsilateral, de aspecto cicatricial. Focos de relleno alveolar bibasales, mayor a izquierda, sugerente de patología infecciosa, de distribución peribroncovascular y periférica. Superficies pleurales sin alteraciones. Corazón de tamaño normal. Derrame pericárdico laminar. Ateromatosis cálcica de aorta, ramas supraaórticas y coronarias. Dilatación aneurismática de aorta ascendente, mide hasta 4 cm, y de aorta abdominal, mide hasta 3 cm. Resto de los vasos mediastínicos de trayecto y calibre normales. No se observan linfonodos mediastínicos aumentados de tamaño. Cambios degenerativos en columna dorsal. Imágenes de aspecto quístico en hígado. Aumento difuso de tamaño de la glándula tiroides,

Impresión:
Focos de relleno alveolar bibasales, mayor a izquierda, de posible etiología infecciosa. Se sugiere controlar. Enfisema buloso de predominio superior y medio. Ateromatosis cálcica aorto-coronaria. Derrame pericárdico laminar Dilatación aneurismática de aorta ascendente y aorta abdominal. Bocio difuso. Quistes hepáticos.